Descripción de hallazgos:
Árbol tráqueo-bronquial principal permeable. Escasas secreciones traqueales. Grandes vasos mediastínicos de trayecto y calibre normales. Atelectasia parcial de los lóbulos inferiores y atelectasias subsegmentarias en el lóbulo superior derecho. Leve derrame pleural izquierdo y laminar derecho. No se observa linfonodos mediastínicos aumentados de tamaño. Corazón de tamaño normal. Laminar derrame pericárdico. En ventana ósea no se identifica lesiones traumáticas ni destructivas.

Impresión diagnóstica:
Derrame pleural izquierdo leve y laminar derecho. Laminar derrame pericárdico. Atelectasias bibasales.